Hallazgos: Examen técnicamente adecuado con buena opacificación de la arteria pulmonar y sus ramas. No se observa defectos de llenado sugerentes de trombos. Tronco de la arteria pulmonar mide 25 mm. Aorta torácica de calibre normal. Cámaras cardíacas de tamaño conservado, con relación ventricular conservada. Pericardio fino. No se observa adenopatías mediastínicas. Superficies pleurales sin alteraciones. Vía aérea principal permeable. No se observa focos de condensación ni nódulos sospechosos. Opacidades en vidrio esmerilado y bandas atelectásicas en LID y língula, de aspecto hipoventilatorio. Tiroides de tamaño normal, con pequeños nódulos hipodensos bilaterales de hasta 5 mm. Catéter de derivación ventrículo peritoneal que transcurre por la pared torácica anterior izquierda, continuo en sus segmentos visibles. No se observa lesiones óseas de aspecto agresivo. Cálculo de 9 mm en lumen de la vesícula biliar.
Impresión: Sin evidencia de tromboembolismo pulmonar. Pequeños nódulos tiroideos bilaterales. Colecistolitiasis.